Informe de TC de tórax

Hallazgos:
Tubo traqueal bien posicionado. Tráquea y bronquios principales permeables, de calibre normal. En el parénquima pulmonar se observa atelectasia de ambos lóbulos inferiores y la porción dependiente de los lóbulos superiores. No se observa focos de condensación. Derrame pleural leve bilateral mayor a izquierda. Aorta y arteria pulmonar de calibre normal. Corazón de tamaño normal, no hay alteraciones en el pericardio. El esófago torácico es de características tomográficas normales, presenta una sonda en su interior cuyo extremo distal está dirigido hacia el abdomen. Hay una vía venosa central que ingresa por vía yugular derecha, con extremo distal a nivel de la vena cava superior.

Impresión:
Atelectasia pasiva bilateral. Leve derrame pleural.